Descripción de hallazgos:
Tráquea y bronquios principales permeables. Engrosamiento bronquial difuso y traqueomegalia por aumento del diámetro anteroposterior traqueal. Condensación irregular de aspecto neoplásico del lóbulo medio, masa pulmonar de 45 mm en língula y algunos nódulos pulmonares bilaterales en lóbulo superior derecho (imagen 87 y 90), paracisural izquierdo (imagen 153) y el de mayor tamaño de 21 mm adyacente a la masa lingular (imagen 185) . Conglomerado adenopático-masa heterogénea de contornos lobulados en mediastino anterior, en situación parasagital izquierda y ventral al arco aórtico. Mide 10,7 x 7,2 cm por 9 cm en sus principales diámetros axiales y cefalocaudal respectivamente, contactando ampliamente el arco aórtico, el origen de los vasos supraaórticos, el tronco y rama izquierda de la arteria pulmonar y la vena pulmonar superior izquierda. Comprime y disminuye el lumen de las venas yugular derecha, de la confluencia yugulo-subclavia izquierda, del tronco innominado y parte de la cava superior. Además contacta el pericardio en su aspecto anterior y superior, sin plano de clivaje de tejido adiposo. Extenso enfisema pulmonar paraseptal y centroacinar de predominio en lóbulos superiores. Ascenso del hemidiafragma izquierdo. Leve derrame pleural izquierdo. No se observa derrame pericárdico. Aorta y vasos supraaórticos permeables y de trayecto conservado, con placas ateromatosas hipodensas, algunas calcificadas. Numerosas adenopatías cervicales inferiores bilaterales, en cadenas mamarias internas, en espacio prevascular, paratraqueales superiores e inferiores, subaórticas, subcarinales e hiliares bilaterales, estas últimas determinan leve compresión del lumen de los bronquios adyacentes. Esqueleto torácico sin lesiones infiltrativas evidentes.

Impresión:
Extenso compromiso de aspecto neoplásico pulmonar y mediastínico, con numerosas adenopatías cervicales, mediastínicas e hiliares bilaterales, con primario de posible origen pulmonar. Parece menos probable neoplasia de origen tímico. Extenso enfisema pulmonar. Leve derrame pulmonar izquierdo Ateromatosis aórtica y de vasos supraaórticos.